TC de tórax
Hallazgos: Examen técnicamente adecuado, con buena opacificación de la arteria pulmonar y sus ramas. No se observan defectos de llene en el árbol arterial pulmonar compatibles con trombos. Tronco de la arteria pulmonar de 31 mm de diámetro. Cámaras cardiacas de tamaño conservado, con relación VD/VI < 1. El resto de los grandes vasos mediastínicos sin alteraciones. No se observan linfonodos mediastínicos aumentados de tamaño. Superficies pleurales y pericardio sin alteraciones. Árbol traqueo-bronquial principal permeable. Pulmones sin imágenes de condensación ni nódulos sospechosos. Atelectasias subsegmentarias lingular inferior y basal anteromedial del lóbulo inferior izquierdo. Esqueleto torácico sin lesiones traumáticas ni destructivas.
Impresión: Examen sin evidencias de tromboembolismo pulmonar. Leve dilatación del tronco de la arteria pulmonar. Atelectasias subsegmentarias lingular y del lóbulo inferior izquierdo.